Informe de TC de tórax

Hallazgos:
Tronco de la arteria pulmonar de calibre normal. No se observa trombos en la circulación arterial pulmonar principal. Aorta torácica permeable y de calibre normal en todos sus segmentos, sin flap de disección ni cambios inflamatorios perivasculares. Corazón de tamaño normal. No se observa derrame pericárdico. Pequeña malformación vascular en el tejido adiposo paracardíaco derecho, descrita en exámenes previos. No se observa adenopatías mediastínicas. No se identifica derrame pleural. Vía aérea principal permeable. Algunas impactaciones mucosas de la vía aérea distal. No se observa focos de condensación. Persisten densidades micronodulares centrolobulillares de predominio en los lóbulos superiores y nódulos sólidos bilaterales, que no han variado significativamente respecto a examen previo. Trayecto de catéter de derivación a través de las partes blandas del hemitórax derecho, con extremo distal intraabdominal. Esqueleto torácico sin lesiones traumáticas ni infiltrativas. Catéter subclavio derecho con extremo distal en vena braquiocefálica derecha.

Impresión:
Examen sin cambios significativos respecto a estudio previo.